Informe de TC de tórax

Hallazgos:
Vía aérea principal permeable. No se observan imágenes de condensación. Nódulo pulmonar subpleural de 5 mm en segmento basal posterior del lóbulo inferior izquierdo (imagen 192) Corazón de tamaño normal. Stent en la DA. Superficies pleurales y pericardio sin alteraciones. Grandes vasos mediastínicos de calibre y trayecto conservados. Placas ateromatosas calcificadas en aorta. No se observan adenopatías mediastínicas. Esqueleto torácico sin lesiones de aspecto agresivo. Reservorio de quimioterapia en región subclavia derecha, con un catéter con extremo distal en aurícula derecha.

Impresión diagnóstica:
Nódulo subpleural en el lóbulo inferior izquierdo, de aspecto indeterminado. Ateromatosis aortica y coronaria.